Informe de TC de tórax
Descripción de hallazgos: Árbol tráqueo-bronquial principal permeable. Pulmones bien insuflados, sin imágenes de condensación. No se observa derrame pleural. No se observa linfonodos mediastínicos aumentados de tamaño. Corazón de tamaño normal, con crecimiento del ventrículo izquierdo, mide 60 mm de diametro trasverso. Válvula aórtica de morfología “en boca de pescado”, sin calcificaciones. Aorta permeable y de trayecto conservado. Mide 34 mm en el plano valvular, 43 mm a nivel de los senos de Valsalva, 34 mm en la región sinotubular, 30 mm en el arco proximal, 27 mm en el arco distal, 22 mm en el istmo y 21 mm en aorta descendente.
Impresión: Dilatación aneurismática de la aorta ascendente. Valvular aortica bicúspide. Dilatación del ventrículo izquierdo.